TOMOGRAFÍA COMPUTADA DE TÓRAX

HALLAZGOS:
Árbol tráqueo-bronquial principal permeable. No se observan imágenes de condensación. Nódulo subpleural de 2mm en segmento basal anterior del lóbulo inferior derecho compatible con linfonodo. Atelectasia subsegmentaria basal izquierda. No se observa derrame pleural. Grandes vasos mediastínicos de trayecto y calibre normal. Calcificaciones parietales del arco aórtico y aorta descendente. Calcificaciones de arterias coronarias. No se observa linfonodos mediastínicos aumentados de tamaño. Corazón de tamaño normal. Hernia hiatal que contiene parte del fondo gastrico y mesenterio edematoso. En cortes abdominales se observan signos de daño hepático crónico, esplenomegalia y ascitis.

IMPRESIÓN DIAGNÓSTICA:
No se demostró diseminación torácica neoplásica. Nódulo pulmonar sugerente de linfonodo. Calcificaciones parietales de la aorta y arterias coronarias. Signos de daño hepático crónico, esplenomegalia y ascitis.